Tomografía computada de tórax

Descripción de hallazgos:
Vía aérea principal permeable. No se observa focos de condensación ni nódulos pulmonares de carácter sospechoso. No se identifica derrame pleural. La aorta ascendente mide 40 mm, no presenta calcificaciones parietales. Restantes vasos del mediastino de calibre normal. Finas calcificaciones en la aorta descendente proximal. Corazón de tamaño normal, no se observa derrame pericárdico. Calcificaciones en arterias coronarias. No se identificaron adenopatías ni lesiones óseas de carácter agresivo.

Impresión:
Ateromatosis aortocoronaria. Dilatación de aorta ascendente.